Tomografía computada de tórax

Hallazgos:
Examen limitado por artefacto de movimiento. Vía aérea central permeable. Engrosamiento de cisura menor y de algunos septos asociado a engrosamiento peribroncovascular lo que impresiona como edema intersticial. Atelectasias bibasales, con condensación y atelectasia de lóbulos basal posterior y lateral derechos y pequeño foco lingular. Multiples nodulos pulmonares bilaterales de predominio apicales de hasta 6 mm, algunos en vidrio esmerilado, otros de de base pleural. Leve derrame pleural bilateral, mayor a derecha. No se observa neumotórax. Aorta torácica de calibre conservado, con algunas placas de ateroma parietales calcificadas. El tronco de la arteria pulmonar mide 33 mm. Corazón de tamaño limite normal alto. No se observa derrame pericárdico. Linfonodos mediastínicos de tamaño normal. Aumento de tamaño normal de la tiroides, con algunas imágenes nodulares en su parénquima. Alteraciones esqueléticas descritas en examen contemporáneo, con masa e partes blandas que impronta la pleura a nivel del cuarto arco costal posterior derecho y del tercero izquierdo, sin cambios significativos respecto a exámenes previos. Secuelas de fracturas costales bilaterales.

Impresión:
Condensación y atelectasia parcial de los lóbulos inferiores y pequeño de la língula. Leve derrame pleural bilateral, mayor a derecha. Algunos signos de edema intersticial pulmonar. Nódulos pulmonares biapicales. Aumento de calibre de arteria pulmonar lo que puede traducir hipertensión pulmonar. Ateromatosis cálcica aórtica. Alteración difusa del esqueleto torácico con fracturas costales y vertebrales, compatibles con diagnóstico de referencia. Bocio y aspecto nodular tiroideo, se sugiere estudio dirigido.